Tomografía computada de tórax

Hallazgos:
Tráquea y bronquios principales permeables. Estructuras vasculares mediastínicas de trayecto y calibre normales. El tronco de la arteria pulmonar mide 27 mm. No se observa linfonodos mediastínicos aumentados de tamaño. Corazón de tamaño normal. Pericardio fino. No se observa foco de condensación pulmonar. No se identifican nódulos pulmonares sospechosos. Superficie pleural lisa. Espondilosis dorsal.

Impresión:
Sin hallazgos patológicos significativos